Tomografía computada de tórax
Descripción de hallazgos: El nódulo cavitado del segmento apicoposterior del lóbulo superior izquierdo mide 2 cm, no presenta cambios de morfología ni tamaño. La región cavitada de este persiste sin variación importante. Adyacente a la lesión no han aparecido otras alteraciones. Los nódulos pulmonares descritos también previamente, algunos de los cuales se encuentran calcificados totalmente no presentan cambios de tamaño. Un nódulo ubicado en el lóbulo superior derecho de 8 mm muestra actualmente una pequeña cavitación periférica. Imágenes de enfisema pulmonar sin variaciones. No han aparecido focos de condensación pulmonar. Opacidad periférica de condensación en el lóbulo inferior derecho que no presenta cambios. Grandes vasos de calibre y configuración normal. Corazón de tamaño normal. No se observa linfonodos hiliares o mediastínicos aumentados de tamaño.
Impresión: Lesión nodular cavitada en el lóbulo superior izquierdo sin cambios al comparar con estudio anterior. Uno de los pequeños nódulos pulmonares visibles a derecha presenta una pequeña cavitación que no estaba presente en estudio anterior. Enfisema pulmonar.